Informe de TC de tórax

Hallazgos:
Examen limitado técnicamente por adquisición en espiración y artefactos de movimiento. No se observan defectos de llene en el árbol arterial pulmonar compatibles con trombos. Tronco de la arteria pulmonar de 22 mm de diámetro. Cámaras cardiacas de tamaño conservado, con relación VD/VI < 1. Grandes vasos mediastínicos sin alteraciones. Ateromatosis calcificada aórtica. No se observan linfonodos mediastínicos aumentados de tamaño. Superficies pleurales y pericardio sin alteraciones. Pulmones hipoinsuflados, con ascenso de hemidiafragma derecho, por neoplasia conocida. Árbol traqueo-bronquial principal permeable. No se observa imágenes de condensación ni nódulos sospechosos. Esqueleto torácico sin lesiones traumáticas ni infiltrativas evidentes. Hernia hiatal.

Impresión:
Examen limitado por artefactos de movimiento e hipoinsuflación. Sin imágenes evidentes de tromboembolismo pulmonar. Ateromatosis calcificada aortica. Hernia hiatal.